Tomografía computada de tórax

Hallazgos:
Árbol traqueo-bronquial principal permeable. Pequeño traqueocele de 7 mm (imagen 11). Pulmones adecuadamente insuflados, sin focos de condensación ni nódulos mayores a 5 mm. Superficies pleurales sin alteraciones. Corazón de tamaño normal. Pericardio sin alteraciones. Grandes vasos mediastínicos de trayecto y calibre conservados. No se identifican linfonodos mediastínicos aumentados de tamaño. Esqueleto torácico sin alteraciones.

Impresión:
Examen sin evidencias de diseminación intratorácica de primario conocido.